INFORME DE TC DE TÓRAX
HALLAZGOS: Tráquea y bronquios principales permeables. Pulmones bien insuflados. No se observan imágenes de condensación ni nódulos mayores de 4 mm. Bandas atelectásicas basales izquierdas y língula. No se observa derrame pleural. Grandes vasos mediastínicos de trayecto y calibre normal. Algunas placas ateromatosas calcificadas en arco aórtico y coronaria izquierda. Corazón de tamaño normal. Pericardio con leve cantidad de líquido. Linfonodos paratraqueales derechos superiores aumentados en número. Esqueleto óseo sin lesiones destructivas.
IMPRESIÓN DIAGNÓSTICA: Leve derrame pericárdico. Ateromatosis aorto-coronaria.